TOMOGRAFÍA COMPUTADA DE TÓRAX
HALLAZGOS: Árbol traqueo-bronquial principal permeable. Extensa enfermedad pulmonar difusa fibrosante, de predominio periférico y distribución basal, bilateral; con áreas de panalización, bronquiectasias y bronquiolectasias por tracción, con algunas zonas de retículo fino. Atenuación en vidrio esmerilado en las zonas de parénquima pulmonar respetadas por la fibrosis. Enisema pulmonar de predominio paraseptal, bilateral y mayor en los lóbulos superiores. No se identifican focos de condensación ni nódulos sospechosos mayores de 3 mm. Superficies pleurales y pericardio sin alteraciones. Corazón aumentado de tamaño. Grandes vasos mediastínicos de calibre normal. La arteria carótida izquierda nace del tronco braquiocefálico. Múltiples linfonodos mediastínicos de aspecto reactivo. Esqueleto torácico sin lesiones traumáticas ni destructivas.
IMPRESIÓN: Enfermedad pulmonary difusa fibrosante, con patrón UIP. Focos de atenuación en vidrio esmerilado parcheado que podrían corresponder a exacerbación de la enfermedad de base o compromiso inflamatorio-infeccioso. Enfisema pulmonar paraseptal. Linfonodos mediastínicos de aspecto reactivo. Cardiomegalia.